Hallazgos: Árbol tráqueo bronquial principal permeable. Pequeños nódulos de 3 y 4 mm en segmento apical del lóbulo superior derecho, segmento superior del lóbulo inferior izquierdo y en el segmento lingular superior (imágenes 95, 144 y 141), los cuales presentan aspecto y tamaño similar a estudio previo, sin cambios. No se observa foco de condensación ni otros nódulos. Superficies pleurales y pericardio sin alteraciones. Corazón de tamaño normal. Calcificaciones en arterias coronarias. Grandes vasos mediastínicos de trayecto y calibre normales. Reservorio de quimioterapia en hemitórax derecho con extremo distal de catéter en vena cava superior. Adenopatía paracardíaca derecha de 10 mm, sin cambios. Esqueleto torácico sin lesiones líticas ni infiltrativas evidentes.
Impresión: Pequeños nódulos pulmonares inespecíficos, sin cambios respecto a estudio previo. Adenopatía paracardíaca derecha, sin cambios. Ateromatosis coronaria.